Informe de TC de tórax

Hallazgos:
Árbol tráqueo-bronquial principal permeable. Grandes vasos mediastínicos de trayecto y calibre normal. Pulmones bien insuflados, sin sombras de condensación. Nódulo de 5 mm diámetro en el segmento anterior del lobulo superior derecho. Nodulo de 6 mm diámetro en el segmento lingular del lobulo superior izquierdo, adosado a la superficie pleural, compatible con linfonodo intrapulmonar. Linfonodo paraaórtico de 10 mm en el eje menor, Linfonodos paracardiacos de 7 y 8 mm de diámetro No se observa derrame pleural. Corazón de tamaño normal.

Impresión:
Pequeño nódulo pulmonar de naturaleza indeterminada en el lóbulo superior derecho. Adenopatías mediastinicas en las localizaciones descritas.